Informe de TC de tórax
Hallazgos: Aorta y vasos supraaórticos de calibre conservado. Placas ateromatosas no oclusivas en el arco aortico y arterias coronarias. No se identifica flan de disección en aorta, tampoco signos de hematoma mural aórtico agudo, Tronco de arteria pulmonar, sus ramas derecha e izquierda de calibre conservado y permeables, sin imágenes de trombo hasta sus ramas segmentarias. Cavidades cardiacas de tamaño normal. Traquea y bronquios principales permeables. Parénquima pulmonar de adecuada transparencia. No se observa focos de condensación ni nodulos No se observa derrame pleural ni neumotórax. Traquea de calibre conservado. Parénquima pulmonar de adecuada transparencia. En los cortes abdominales altos se observa imagen hipervascular hepática de 25mm. Signos de nefropatía crónica bilateral.
Impresión diagnóstica: Examen sin evidencias de disección aortica Ateromatosis calcica aortica y de arterias coronarias Lesión hepática hipervascular que se sugiere estudiar en forma dirigida. Signos de nefropatía crónica.